Informe de TC de tórax

Descripción de hallazgos:
Tubo traqueal de 16 mm de la carina, en posición baja. Vía venosa central principal permeable. Respecto a control previo se observa la persistencia de numerosos focos de condensación bilaterales predominantemente peribronquiales, con cierto respeto subpleural y de mayor densidad, muchos de los cuales muestran morfología en banda y se asocian a disminución del volumen pulmonar y distorsión de la arquitectura bronquial. Existe mayor compromiso hacia el aspecto posterior de ambos campos pulmonares, siendo mayor a derecha. Superficies pleurales y pericardio sin alteraciones. Corazón de tamaño normal. Calcificaciones coronarias y en aorta descendente. Grandes vasos mediastínicos de trayecto y calibre normales. Vía venosa yugular derecha con extremo distal insinuado vena cava superior. Linfonodos mediastínicos menores de 10mm. Sonda enteral avanzada al abdomen. Resto sin cambios.

Impresión:
Control de neumonía covid19 conocida, con persistencia de condensaciones predominantemente peribronquiales, asociando disminución de volumen y distorsión de la arquitectura bronquial. Estos hallazgos observados, han sido descritos en neumonía organizada. Tubo traqueal en posición baja.